TOMOGRAFÍA COMPUTADA DE TÓRAX

HALLAZGOS:
Examen con artefacto de movimiento que limita la interpretación de las imágenes. Tráquea permeable. Ocupación por secreciones del lumen del bronquio fuente izquierdo y de los bronquios lobar inferior y distales de dicho lóbulo. Pulmones hipoinsuflados. Foco de condensación del segmento lateral del lóbulo medio y foco de condensación con opacidad en vidrio esmerilado periférico en el segmento anterior de LSD. Pequeños focos de opacidad en vidrio esmerilado en ambos lóbulos superiores más prominentes a izquierda. Derrame pleural bilateral leve con atelectasia pasivas basales. Trombo en la arteria pulmonar para el lóbulo medio. No se identifican otros defectos de llene en el árbol arterial pulmonar en este estudio no angiográfico. Corazón de tamaño aumentado, con dilatación del VI y ambas aurículas. Trombos en la pared posterolateral de la aurícula derecha con extensión a la orejuela derecha y en el ápex del ventrículo izquierdo. Leve derrame pericárdico. Ateromatosis coronaria. Calcificaciones en el anillo mitral. Tronco de la arteria pulmonar mide 33 mm. Aorta ascendente mide 41 mm. Ateromatosis de la aorta torácica y vasos supraaórticos con placas parcialmente calcificadas marginales. No se observa linfonodos mediastínicos aumentados de tamaño. Cambios degenerativos y osteoporosis de la columna dorsal con acuñamiento anterior del cuerpo vertebral de D12 y hundimiento del platillo vertebral superior del cuerpo vertebral de D3. Hundimiento de la cortical del aspecto posterior del la cabeza humeral derecha. Signos de edema del tejido adiposo subcutáneo de la pared cardíaco abdominal.

IMPRESIÓN:
Tromboembolismo pulmonar del lóbulo medio, sin signos de sobrecarga del VD. Trombos en aurícula - orejuela derecha y en VI .Cardiomegalia. Focos de condensación del lóbulo medio y lóbulo superior derecho que pueden corresponder a infartos pulmonares. Opacidades en vidrio esmerilado bilaterales que pueden ser de origen inflamatorio. Derrame pleural bilateral leve. Leve derrame pericárdico. Dilatación de aorta ascendente y del tronco arterial pulmonar. Ateromatosis aortocoronaria y de vasos supraaórticos. Fracturas compresivas de los cuerpos vertebrales de D3 y D12.